TC de tórax

Descripción de hallazgos:
Tráquea y bronquios fuentes permeables. Pulmones poco insuflados. Pequeño nódulo pulmonar solido en el segmento superior del lóbulo inferior derecho, sin cambios. Aumento de cuantía del derrame pleural bilateral leve a derecha y moderado - severo a izquierda. Determinan atelectasias pasivas del lóbulo inferior izquierdo, parte del lóbulo superior izquierdo de los segmentos basales de lóbulo inferior derecho. Corazón de tamaño normal. Mínimo derrame pericárdico. Persisten de similar tamaño los conglomerados adenopáticos ubicados en todos los grupos mediastínicos a excepción de los grupos hiliares. Múltiples adenopatías cervicales bajas, subclavias izquierdas y axilares izquierdas, éstas últimas de leve mayor tamaño en estudio previo, algunas con centro de menor densidad, posiblemente ncrótico. Engrosamiento esofágico de aspecto neoplásico de aproximadamente 40 x 63 mm en sus diámetros transversos mayores, con similar extensión cefalocaudal (desde la unión gastroesofágica hasta el espacio subcarinal) que determina estenosis y dilatación del esófago proximal, el que presenta abundante contenido hidroaéreo. No han aparecido lesiones óseas de aspecto agresivo.. Cambios degenerativos de la columna dorsal. Leve enfisema subcutáneo en región cervical inferior derecha.

Impresión:
Aumento del derrame pleural, moderado - severo a izquierda y leve a derecha. Atelectasia pasiva del LII y parte del LSI. Múltiples adenopatías mediastínicas, cervicales y axilares. Engrosamiento parietal del esófago distal de aspecto neoplásico, que determina estenosis. Nódulo pulmonar indeterminado, sin cambios.